Hallazgos:
Tráquea y bronquios principales permeables. Grandes vasos mediastínicos de trayecto y calibre normal. El tronco de la arteria pulmonar mide 29 mm. Escasas placas calcificadas en las paredes aórticas, tronco supraaórticos y territorio de arterias coronarias. Discreto aumento de tamaño del ventrículo izquierdo. Finas bandas atelectásicas en el segmento anterior del lóbulo superior derecho, segmento medial del lóbulo medio y segmento singular inferior. La banda atelectasica del segmento lingular inferior mas el cojinete adioposo epipericardico son responsables de la opacidad de la base izquierda visible en Rx simple. Lipomatosis mediastínica que es responsable del ensanchamiento mediastínico evidenciado en radiografía simple. Acentuada espondilosis dorsal.

Impresión:
Atelectasias subsegmentarias en los segmentos mencionados. Lipomatosis mediastínica.